INFORME DE TC DE TÓRAX
HALLAZGOS: Adecuada expansión de ambos campos pulmonares. No se observa focos de condensación ni masas. Nódulo subpleural diagragmático de 6 mm en el segmento basal medial del lóbulo inferior derecho. Nódulo de 3 mm en el segmento anterior del lobulo superior derecho. Nódulo de 5 mm en el segmento basal posterior del lobulo inferior derecho. Nódulo en vidrio esmerilado de 3 mm en el segmento lingular inferior. Traquea y bronquios principales de calibre y trayecto conservado. Grandes vasos mediastínicos de calibre y trayecto conservado. Corazón de tamaño normal. No se evidencian adenopatías mediastínicas. No se observa derrame pleural ni pericárdico.
IMPRESIÓN: Examen sin signos sugerentes de fibrosis pulmonar. Nódulos pulmonares de naturaleza indeterminada.